Tomografía computada de tórax
Hallazgos: Árbol tráqueo-bronquial principal permeable. Las estructuras vasculares mediastínicas no presentan variaciones, salvo una variante anatómica (arteria subclavia derecha aberrante). Cámaras cardíacas de tamaño normal. Derrame pleural bilateral de moderada cuantía, mayor a derecha. Focos de condensación en ambos lóbulos inferiores, posiblemente por fenómenos de atelectasia pasiva. No se observa neumotórax. Fractura por aplastamiento de los cuerpos vertebrales D7 y D8, con leve retropulsión del muro posterior de D8. Línea venosa con su extremo distal en vena cava superior.